TC de tórax

Hallazgos:
Examen técnicamente adecuado, con buena opacificación de la arteria pulmonar y sus ramas. Defectos de llene en la porción distal de la arteria pulmonar derecha, compatible con trombo agudo, que se extiende hacia la arteria segmentaria anterior para el lóbulo superior y las arterias para los lóbulos medio e inferior. Arteria pulmonar izquierda sin alteraciones. Tronco de la arteria pulmonar de 27 mm de diámetro. Cámaras cardiacas de tamaño conservado, con relación VD/VI < 1. No se observan trombos intracavitarios. Grandes vasos mediastínicos sin alteraciones. No se observan linfonodos mediastínicos aumentados de tamaño. Derrame pleural derecho, laminar. No se observa derrame pericárdico. Árbol traqueo-bronquial principal permeable. Pulmones parcialmente insuflados, con condensaciones periféricas en lóbulos superior e inferior, algunas cuneiformes, sugerentes de infarto pulmonar. Opacidades en vidrio esmerilado y atelectasias subsegmentarias en el lóbulo inferior izquierdo. Esqueleto torácico sin lesiones.

Impresión:
Hallazgos compatibles con Tromboembolismo pulmonar agudo de la arteria pulmonar derecha y ramas segmentarias, sin signos de sobrecarga del VD. Condensaciones en pulmonares derechas, que pueden corresponder a áreas de infarto pulmonar. Atelectasias subsegmentarias basales izquierdas. Derrame pleural derecho, laminar.